TC de tórax
Descripción de hallazgos: Árbol traqueo-bronquial principal permeable. Pulmones sin focos de condensación. Nódulos de 5 mm en el segmento basal posterior del LID (imagen 239, serie 1) y de 4 mm en el segmento superior del LII (imagen 142). Superficies pleurales y pericardio sin alteraciones. Corazón de tamaño normal. Grandes vasos mediastínicos de calibre normal. Escasa ateromatosis aórtica. Linfonodo en la cadena mamaria interna derecha de 4 mm. No se observan linfonodos mayores de 10 mm. Lesión nodular en la mama derecha en el cuadrante superior medial, polilobulada, sólida, que mide aproximadamente 30 x 24 mm. Várices periesofágicas y hernia hiatal por deslizamiento. Esqueleto torácico sin lesiones de aspecto agresivo. Tiroides aumentada de tamaño, presenta nódulos hipodensos bilaterales de hasta 7 mm y algunas calcificaciones en el lóbulo izquierdo.
Impresión: Pequeños nódulos pulmonares de naturaleza indeterminada. Lesión mamaria derecha de aspecto neoplásico, en contexto de diagnóstico de referencia. Várices periesofágicas. Bocio nodular. Pequeña hernia hiatal.